Antecedentes clínicos:
Paciente en hemodiálisis, con accesos vasculares frustros múltiples.

Hallazgos:
Vía aérea principal permeable. Secreciones en la carina y bronquios fuentes. No se observa focos de condensación. Leve enfisema pulmonar paraseptal, con algunas bulas apicales. No se observa nódulos sospechosos. Atelectasia parcial de los lóbulos inferiores. Leve derrame pleural bilateral. Tronco de la arteria pulmonar y aorta torácica permeables y de calibre conservado. Placas de ateroma parcialmente calcificadas aórticas. Trombosis del segmento más bajo de las venas yugulares internas, de las venas braquiocefálicas, de la vena subclavia derecha y de la porción craneal de la vena cava superior, la que hacia caudal hasta permeable pero es de pequeño calibre, mide 7,5 mm. Desarrollo de múltiples colaterales venosas en la pared torácica y en el mediastino. Corazón aumentado de tamaño, por crecimiento de las cámaras izquierdas. Calcificación del anillo mitral y en las arterias coronarias. No se observa derrame pericárdico. Linfonodos mediastínicos de tamaño normal. Esqueleto torácico sin lesiones destructivas, con alteración difusa de la densidad, impresiona en el contexto de nefropatía crónica. Numerosos quistes hepáticos y renales bilaterales, descritos en tomografía de abdomen reciente. Ha aparecido líquido libre peritoneal perihepático leve.

Impresión:
Leve derrame pleural bilateral. Trombosis de aspecto crónico subclavia derecha, yugular y braquiocefálica bilateral y parcial de vena cava superior. Leve enfisema pulmonar. Cardiomegalia. Ateromatosis aortocoronaria.